TC DE TÓRAX
HALLAZGOS: Árbol tráqueo-bronquial principal permeable. Grandes vasos mediastínicos de trayecto y calibre normal. Calcificaciones parietales a nivel de arco aortico y aorta descendente Persisten las opacidades nodulares en vidrio esmerilado bilaterales sin componente sólido, de menor densidad y tamaño en relación a control previo. Pequeño foco en vidrio esmerilado subpleural asociado a opacidades lineales irregulares en segmento lateral de lóbulo inferior derecho, sin cambios significativos. Quistes subpleurales en lóbulo inferior izquierdo sin cambios. Banda atelectásica en língula. No se observa derrame pleural. No se observa linfonodos mediastínicos aumentados de tamaño. Corazón de tamaño normal.
IMPRESIÓN: Disminución de los focos de vidrio esmerilado nodular bilateral Quistes pulmonares en el lóbulo inferior izquierdo sin cambios.